TC de tórax
Hallazgos: Árbol traqueobronquial principal permeable. Múltiples focos de condensación y vidrio esmerilado, con patrón perilobulillar y distribución periférica, con algunas áreas de engrosamiento septal con apariencia de empedrado, que comprometen todos los lóbulos pulmonares de predominio hacia los lóbulos inferiores. Atelectasias subsegmentarias bibasales. Superficie pleural y pericardio sin alteraciones Corazón de tamaño normal. Grandes vasos mediastínicos de trayecto calibre normal. Pequeña adenopatía subcarinal de 10 mm en su eje menor. No se observan lesiones óseas de aspecto agresivo. Hígado presenta algunos signos de daño hepático crónico caracterizado por aumento del tamaño del lóbulo caudado, discreta atrofia del segmento medial y aumento de la amplitud de las cisuras.
Impresión diagnóstica: Neumonía multifocal con patrón sugerente de COVID-19. Pequeña adenopatía mediastínica, probablemente reactiva. Signos de daño hepático crónico.